Informe de TC de tórax

Descripción de hallazgos:
Examen técnicamente limitado por artefacto de movimiento. Tráquea y bronquios principales permeables. Opacidades bilaterales difusas en vidrio esmerilado. En el lóbulo superior izquierdo se observa al menos 2 nódulos de 12mm (imagen 78) y de 7mm (imagen 121) asociado a engrosamiento de los septos interlobulillares basales bilaterales Moderado derrame pleural bilateral. Pericardio sin alteraciones. Aumento de tamaño cardiaco con calcificacion en valvula mitral Grandes vasos mediastínicos de calibre normal. Ateromatosis aórtica, coronaria y de troncos supraaórticos. Adenopatías mediastínicas paratraqueal inferior izquierda y subcarinales de hasta 12mm. Esqueleto torácico sin lesiones traumáticas ni infiltrativas evidentes. En el lóbulo hepático derecho se observa una lesión hipodensa de contornos irregulares de 58 x 27mm con una imagen sugerente de cálculo en su interior y una lesión focal hipodensa, redondeada, periférica 13mm que podría corresponder a un quiste. Lesiones escleròticas en el 11 costilla izquierda y enla 12 a derecha

Impresión:
Opacidades bilaterales difusas en vidrio esmerilado asociado a engrosamiento de los septos interlobulillares basales bilasales que plantean dentro de sus diagnosticos diferenciales edema de pulon y linfangitis carcinomatosa Nódulos pulmonares izquierdos de aspecto sospechoso. Adenopatías mediastínicas. Moderado derrame pleural bilateral. Aumento de tamaño cardiaco consignos de valvulopatìa mitral Ateromatosis aórtica, coronaria y de troncos supraaórticos. Lesiones focales hepáticas que se sugiere estudiar dirigidamente. Lesiones blasticas en las costillas 11 izquierda y 12 a derecha